TC de tórax

Hallazgos:
Árbol tráqueo-bronquial principal permeable. Tubo traqueal a menos de 1 cm de la carina. Condensación con broncograma aéreo de todo lóbulo inferior derecho, ya no es visible derrame pleural derecho. Tubo de drenaje con extremo distal en tercio medio del hemitórax. Neumotórax marginal derecho. Leve derrame pleural izquierdo, de menor cuantía que en examen previo, con condensación de aspecto atelectásica del parénquima adyacente. Grandes vasos mediastínicos de trayecto y calibre normal. Algunas adenopatías paratraqueales derechas de hasta 11mm de diámetro menor. Corazón de tamaño normal, con stent ubicado en segmento proximal de coronaria derecha. Leve derrame pericárdico. Catéter Swan Ganz con extremo distal ubicado en arteria pulmonar derecha. Clips quirúrgicos en relación a vasos subclavios derechos. Rodeando esta zona se observa colección hiperdensa de aproximadamente 5,5 x 4,4 x 13cm, que se extiende a lóculos hipodensos en región axilar y anterior a la escápula. Inmediatamente superior y anterior a la arteria subclavia derecha se observa una pequeña imagen ovalada, de 10 mm que acumula medio de contraste, donde impresiona estar parcialmente contenido y ser responsable de un foco de sangrado activo. Se observa además aumento de volumen de los planos musculares y edema del tejido subcutáneo.

Impresión diagnóstica:
Extenso hematoma de la pared torácica derecha con extensión a región axilar, con signos de sangrado activo a nivel de los vasos subclavios derechos. Posible pseudoaneurisma de arteria subclavia derecha. Condensación de aspecto neumónico del lóbulo inferior derecho. Neumotórax marginal derecho. Leve derrame pleural izquierdo menor a examen previo. Tubo traqueal en posición baja.